Descripción de hallazgos:
Tráquea y bronquios principales y permeables. Pequeño traqueocele superior derecho. En el lóbulo superior derecho se observa un proceso cicatricial con disminución de volumen y retracción asociado a engrosamiento del tejido adiposo extrapleural. No se observan nódulos pulmonares ni focos de condensación. Superficies pleurales sin alteraciones. En el mediastino los grandes vasos tienen configuración y calibre normal. No se observan linfonodos hiliares o mediastínicos aumentados de tamaño.

Impresión:
Examen signos de diseminación secundaria intra torácica. Proceso cicatricial del lóbulo superior derecho. Pequeño traqueocele.